Informe de TC de tórax
Hallazgos: Árbol traqueo-bronquial principal permeable, con tubo traqueal a 65 mm de la carina. Bronquiectasias cilíndricas y varicosas en todos los segmentos pulmonares, que predominan hacia los lóbulos inferiores, mayor a derecha, con contenido aéreo. Pulmones sin imágenes de condensación ni nódulos mayores de 5 mm. Atelectasia parcial del lóbulo medio y atelectasias subsegmentarias en lóbulo inferior derecho. Leve enfisema centrolobulillar y en menor medida paraseptal. Leve derrame pleural derecho. Pericardio sin alteraciones. Corazón de tamaño normal. Grandes vasos mediastínicos de trayecto y calibre normales. Ateromatosis aórtica y de troncos supraaórticos, con algunas placas hipodensas de superficie irregular y ulceradas. No se observan linfonodos mediastínicos aumentados de tamaño. Esqueleto torácico sin lesiones destructivas ni infiltrativas evidentes. Hernia diafragmática anterior derecha con ascenso de parte del colon de un transverso hacia el tórax.
Impresión: Bronquiectasias bilaterales, de predomino en lóbulos inferiores. Hernia diafragmática anterior derecha con ascenso del colon transverso y atelectasia parcial del lóbulo medio y lóbulo inferior derecho secundaria. Leve enfisema pulmonar. Leve derrame pleural bilateral. Ateromatosis aórtica con algunas placas hipodensos ulceradas.